TC de tórax

Descripción de hallazgos:
Se obtiene contraste adecuado de la arteria pulmonar y de sus ramas. El tronco de la arteria pulmonar mide 3 cm de diámetro. No identifico defectos de llene sugerentes de trombos. Aorta de calibre normal. Arbol tráqueo bronquial principal permeable. No se observa focos de condensación ni derrame pleural. No se observa linfonodos mediastínicos aumentados de tamaño.

Impresión diagnóstica:
Examen negativo para tromboembolismo pulmonar.